Tomografía computada de tórax
Hallazgos: Examen técnicamente adecuado, con opacificación apropiada de la arteria pulmonar y sus ramas. No se observan defectos de llenado en la circulación arterial pulmonar compatibles con trombos. Tronco de la arteria pulmonar mide 24 mm de diámetro. Grandes vasos mediastínicos restantes de calibre normal. Cámaras cardiacas de tamaño conservado, con relación VD/VI < 1. Árbol traqueo-bronquial central permeable. Pulmones adecuadamente insuflados, sin imágenes de condensación ni nódulos de aspecto sospechoso. Nódulo subpleural poligonal de 4 mm en LM (imagen 220), que impresiona corresponder a linfonodo intrapulmonar. Bronquiectasias cilíndricas subsegmentarias aisladas en el segmento superior del LII y en segmento anterior del LID, con escaso contenido mucoso. Superficies pleurales y pericardio sin alteraciones. No se observan linfonodos mediastínicos aumentados de tamaño. Esqueleto torácico sin lesiones de aspecto agresivo.
Impresión: Sin evidencia de tromboembolismo pulmonar ni neumonía. Bronquiectasias cilíndricas aisladas en lóbulos inferiores.